Informe de TC de tórax

Hallazgos:
Tráquea y bronquios principales permeables, tubo traqueal bien posicionado. Atelectasia pasiva de los segmentos basales de ambos lóbulos inferiores. Derrame pleural bilateral de moderada cuantía, sin realce de las hojas pleurales. Aorta y arteria pulmonar de calibre normal. Corazón aumentado de tamaño, crecimiento de aurícula izquierda. Derrame pericárdico de leve cuantía. No observo focos de consolidación del parénquima pulmonar. Vía venosa derecha con extremo distal en vena cava superior, la que se ve permeable.

Impresión diagnóstica:
Derrame bilateral, atelectasia pasiva bibasal. Cardiomegalia, leve derrame pericárdico.